Informe de TC de tórax
Hallazgos: Examen técnicamente adecuado, con buena opacificación de la arteria pulmonar y sus ramas. No se observan defectos de llene en el árbol arterial pulmonar compatibles con trombos. Tronco de la arteria pulmonar de 22 mm de diámetro. Cámaras cardiacas de tamaño conservado, con relación VD/VI < 1. Grandes vasos mediastínicos sin alteraciones. No se observan linfonodos mediastínicos aumentados de tamaño. Leve derrame pleural derecho. Pericardio sin alteraciones. Árbol traqueo-bronquial principal permeable. Foco de condensación triangular en segmento lateral del lóbulo medio, de base pleural y densidad heterogénea. No se identifican nódulos de aspecto sospechosos. Esqueleto torácico sin lesiones.
Impresión: Examen sin evidencias de tromboembolismo pulmonar agudo. Foco de condensación en el segmento lateral del lóbulo medio . Leve derrame pleural derecho.